DESCRIPCIÓN DE HALLAZGOS:
Árbol tráqueo bronquial principal permeable. Especialmente no se observan dilataciones bronquiales patológicas. No se observa focos de condensación ni nódulos pulmonares mayores a 4 mm. Atelectasias subsegmentarias en el lóbulo medio. Superficies pleurales y pericardio sin alteraciones. Corazón de tamaño normal. Grandes vasos mediastínicos de calibre y trayecto conservados. Calcificaciones parietales en aorta descendente. No se observa linfonodos hiliares ni mediastínicos mayores a 10 mm. Esqueleto torácico sin alteraciones destructivas. Hernias diafragmáticas posteriores bilaterales con contenido adiposo.

IMPRESIÓN:
Ateromatosis cálcica aórtica.